Descripción de hallazgos: Vía aérea principal permeable. No se observa focos de condensación ni nódulos pulmonares sospechosos. Pequeño nódulo sólido en el segmento anterior del lóbulo superior derecho de 4 mm, sin cambios. No se identifica derrame pleural. Grandes vasos mediastínicos de calibre normal. Corazón de tamaño normal. Nódulos tiroideos bilaterales, sin cambios. Linfonodos cervicales inferiores, supraclaviculares, axilares y retropectorales bilaterales, así como paracardíacos derechos aumentados de tamaño hasta 25 mm en las regiones axilares, sin cambios significativos. Secuelas de fracturas costales derechas.
Impresión: Adenopatías cervicales inferiores, axilares bilaterales y paracardíacos derechas, sin cambios. Nódulos tiroideos.